TC DE TÓRAX

DESCRIPCIÓN DE HALLAZGOS:
Árbol traqueo-bronquial principal permeable. Retículo subpleural y con gradiente apico-basal, asociado a algunas bronquiolectasias por tracción, y escaso vidrio esmerilado hacia las bases. No se observa panal. Pequeños nódulos pulmonares (al menos 4), el mayor de ellos en el segmento basal lateral del LID de 6 mm. Superficies pleurales y pericardio sin alteraciones. Corazón de tamaño normal. Aorta torácica y arteria pulmonar de calibre normales. Leve ateromatosis aortica calcificada. No se observan linfonodos mediastínicos mayores de 10 mm. Esqueleto torácico sin lesiones traumáticas ni infiltrativas evidentes.

IMPRESIÓN:
Enfermedad pulmonar intersticial difusa con elementos de fibrosis asociado a colagenopatía. Nódulos pulmonares inespecíficos. Leve ateromatosis aortica calcificada.